Tomografía computada de tórax
Hallazgos: Parcial opacificación del territorio venoso que dificulta la interpretación La vena yugular interna permeable con un catéter de hemodiálisis que alcanza hasta la aurícula derecha. Vena yugular interna izquierda disminuida de calibre en su región distal. El tronco venoso braquiocefálico izquierdo de calibre conservado, permeable, sin trombos. La vena subclavia izquierda parcialmente definida, de menor calibre normal que lo esperado. Grandes vasos arteriales mediastínicos son de calibre y trayecto habitual. Normal nacimiento de los troncos arteriales supraaórticos, los cuales se mantienen de calibre normal en todo su trayecto. Tronco de la arteria pulmonar de 26 mm de diámetro. Tráquea y bronquios principales permeables. No se observa imágenes de condensación, derrame pleural ni nódulos pulmonares sospechosos. Corazón de tamaño normal. Mínima ateromatosis calcificada aortocoronaria. Pericardio sin alteraciones. Linfonodos mediastínicos menores a 10 mm. Cambios degenerativos de columna dorsal. No se observan lesiones activas ni destructivas.
Impresión: Parcial definición de venas subclavias, ambas permeables. Disminución de calibre de la vena yugular interna izquierda distal. Catéter venoso en la aurícula derecha.